TC DE TÓRAX

DESCRIPCIÓN DE HALLAZGOS:
Examen técnicamente adecuado, con buena opacificación de la arteria pulmonar y sus ramas. No se observan defectos de llene en el árbol arterial pulmonar compatibles con trombos. Tronco de la arteria pulmonar de 27mm de diámetro. Cardiomegalia global, en mayor medida a expensas de cavidades izquierdas. Ateromatosis multisegmentaria de todos los grandes vasos mediastínicos. Ambas arterias carótidas se originan de un tronco común y la subclavia se origina en la región posterior derecha del arco aórtico. Ateromatosis calcica irregular de aorta torácica con pequeñas ulceras desde nivel de T11 hacia caudal. Aumento en el número de linfonodos mediastínicos. Adenopatía subcarinal de 15 mm de diámetro menor, Leve cantidad de líquido pericárdico. Árbol traqueo-bronquial principal permeable. Leve enfisema centrolobulillar apical derecho. Pulmones poco insuflados, con opacidades bilaterales difusas en vidrio esmerilado, que pueden estar en el contexto de algún grado de congestión, menos probablemente secundarias a hipoinsuflación. Derrame pleural bilateral, mayor a izquierda. Incidentalmente en cortes abdominales se observan signos de nefropatía crónica bilateral.

IMPRESIÓN:
Ateromatosis calcica aórtica irregular con pequeñas ulceras visibles desde aorta torácica a distal, según lo descrito. Aumento en el número de linfonodos mediastínicos. Adenopatía subcarinal. Cardiomegalia global. Derrame pleural bilateral, mayor a izquierda.